Tomografía computada de tórax
Antecedentes clínicos: CA tiroides. Control. Se cuenta con tomografía previa para comparar, la última de agosto de 2015.
Hallazgos: Tráquea y bronquios permeables. Persisten los nódulos pulmonares bilaterales sin cambios significativos al comparar con estudio anterior. El mayor de ellos ubica en el lóbulo inferior derecho, mide 7 mm (imagen 98). No han aparecido otros nódulos. No se observan focos de condensación. Engrosamiento nodular anterior pleural, similar al estudio previo. Aorta torácica y arteria pulmonar de calibre conservado. Corazón de tamaño normal. No se observan adenopatías mediastínicas. Ganglios periesofágico aumentados de tamaño, sin cambios. No se observan adenopatías cervicales inferiores, infraclaviculares. Estructura ósea sin lesiones.
Impresión: Nódulos pulmonares sin cambios significativos. Adenopatías periesofágicas y engrosamiento nodular anterior pleural derecho también sin cambios.